Tomografía computada de tórax
Descripción de hallazgos: Árbol traqueo-bronquial principal permeable. No se observa imágenes de condensación ni nódulos mayores de 5 mm. Pequeño nódulo subpleural de 2 mm en el segmento posterior del lóbulo superior derecho, que puede corresponder a impactación mucosa. Grandes vasos mediastínicos de calibre y trayecto conservados. Arterias bronquiales dilatadas hasta 3 mm, con origen en arco aórtico. Corazón de tamaño normal. Pericardio sin alteraciones. No se observa derrame pleural. No se identifica adenopatías mediastínicas. Esqueleto torácico sin lesiones de aspecto infiltrativo. Cambios degenerativos en columna dorsal y acuñamiento anterior del 7º cuerpo vertebral dorsal. Secuelas de fracturas del cuarto, quinto y sexto arcos costales anteriores izquierdos. Pequeñas hernias de Bochdalek bilaterales con contenido adiposo. Nódulos tiroideos derechos hipodensos de hasta 10 mm.
Impresión: Sin evidencias de diseminación secundaria. Dilatación de arterias bronquiales. Pequeños nódulos tiroideos derechos. Acuñamiento vertebral dorsal medio.